TC de tórax

Hallazgos:
Árbol tráqueo-bronquial principal permeable. Grandes vasos mediastínicos de trayecto y calibre normal. Aorta con engrosamiento y calcificaciones parietales. Pulmones bien insuflados. Escasos quistes quistes pulmonares en las bases, compatible con cambios asociado a la edad. Pequeño nódulo subpleural poligonal de 5 mm en lóbulo medio, de aspecto inespecífico. En el lóbulo inferior derecho se observa pequeño foco de fibrosis pulmonar periosteofitos. No se observa derrame pleural. No se observa linfonodos mediastínicos aumentados de tamaño. Corazón de tamaño normal.

Impresión:
Sin evidencias de lesión neoplásica en tórax. Nódulo pulmonar en lóbulo medio de aspecto inespecífico, posiblemente linfonodo intrapulmonar.